TC de tórax

Hallazgos:
Vía aérea central permeable. No se observan focos de condensación. Finas bandas atelectásicas basales izquierdas. Superficies pleurales y pericardio sin alteraciones. Corazón de tamaño normal. Grandes vasos mediastínicos de trayecto y calibre normales. No se observan linfonodos mediastínicos aumentados de tamaño. Fracturas no desplazadas del arco costal posterior derecho de cuarta y quinta costillas.

Impresión diagnóstica:
Fracturas no desplazadas de la cuarta y quinta costillas derechas.